Tomografía computada de tórax
Hallazgos: Árbol traqueo-bronquial principal permeable. Áreas de retículo subpleural que compromete desde los vértices hasta las bases pulmonares, con gradiente ápico - basal en ambos campos pulmonares, asociados a extensas bronquiolectasias y bronquiectasias por tracción, sin panalización como rasgo predominante. Algunos quistes en segmento basal posterior izquierdo. No se observan focos de condensación ni nódulos mayores a 6 mm. No se observa derrame pleural. Corazón de tamaño aumentado, principalmente por aurícula derecha de tamaño aumentado. Calcificaciones coronarias. Tronco de arteria pulmonar aumentado de diámetro, de 41 mm. Calcificaciones parietales aórticas, subclavia izquierda y en válvula aórtica. Adenopatía paratraqueal inferior derecha de 11 mm. No se observa signos de lesiones óseas infiltrativas.
Impresión: Signos de enfermedad pulmonar difusa fibrosante con patrón de posible UIP. Pudiera corresponder a una UIP o a una NSIP fibrosa. Signos de hipertensión pulmonar. Adenopatía paratraqueal inferior derecha, posiblemente en contexto de patología pulmonar difusa. Cardiomegalia. Ateromatosis aortica y coronaria.